INFORME DE TC DE TÓRAX
HALLAZGOS: Vía aérea principal permeable. No se observa imágenes de condensación. Numerosos nódulos pulmonares bilaterales, que no han variado significativamente en número ni tamaño respecto a exámenes previos. Focos de fibrosis cortical en el lóbulo superior derecho y lóbulo medio, post actínica. Suturas metálicas en el lóbulo medio. No se observa derrame pleural ni neumotórax. Tronco de la arteria pulmonar aumentado de calibre hasta 34 mm. Aorta torácica permeable y de calibre normal. Corazón de tamaño normal. Linfonodos mediastínicos levemente aumentados de tamaño. Fracturas costales antiguas de arcos posteriores derechos.
IMPRESIÓN: Nódulos pulmonares bilaterales de naturaleza indeterminada, estables en tamaño. Cambios fibrosos en lóbulo superior derecho y lóbulo medio de aspecto post actínico. Aumento de calibre de la arteria pulmonar. Fracturas costales antiguas derechas.